TC de tórax
Hallazgos: Aorta de calibre conservado, algo elongada y de trayecto tortuoso en la porción descendente. Algunas placas ateromatosas en el arco aórtico que se extienden al origen de la subclavia izquierda. Las principales medidas de la aorta son: - Anillo valvular: 25 x 21 mm - Porción sinusal: 31 x 32 mm - Unión sinotubular: 29 x 30 mm - Aorta ascendente: 33 x 34 mm - Arco aórtico: 28 mm - Aorta descendente: 23 mm Las principales ramas abdominales (tronco celíaco, arteria mesentérica superior y arterias renales) son de calibre y trayecto normales, con pequeña placa calcificada en el origen de la mesentérica superior, que no determina estenosis significativa. Arteria subclavia derecha aberrante, como variante anatómica. El resto de los vasos supraaórticos son de origen y trayecto normales. Tronco de la arteria pulmonar de 27 mm de diámetro. No se observan defectos de llene en el árbol arterial pulmonar compatibles con trombos. Cámaras cardiacas de tamaño en el límite superior de lo normal. Relación VD/VI mayor a 1, con leve dilatación del VD. Pericardio sin alteraciones. Árbol traqueo-bronquial principal permeable. Engrosamiento bronquial y secreciones parcialmente obstructivas en relación al bronquio para la língula y lóbulos inferiores. No se observan imágenes de condensación ni nódulos sospechosos. Focos de atenuación en vidrio esmerilado parcheados, más evidentes en lóbulo medio y língula. Leve enfisema pulmonar paraseptal. No se observa derrame pleural. No se identifican linfonodos mediastínicos aumentados de tamaño. Esqueleto torácico sin lesiones traumáticas ni destructivas. Cambios degenerativos de la columna dorsolumbar.
Impresión: Examen sin evidencia de aneurisma de aorta torácica. Focos de atenuación en vidrio esmerilado en lóbulo medio y língula, de probable etiología inflamatoria. Leve enfisema pulmonar paraseptal.